DESCRIPCIÓN DE HALLAZGOS:
El examen confirma la presencia de un voluminoso hematoma, que mide 9 x 4,5 cm, se ubica adyacente a la cara inferior del corazón, a nivel del surco aurículo-ventricular, por debajo del plano pericárdico, comprime en forma significativa a la aurícula y ventrículo derechos y al seno coronario el cual se observa filiforme. Esta colección hemática es espontáneamente hiperdensa, y presenta un área de sangramiento activo caracterizado por una colección de contraste de unos 3,5 cm, que se origina en una solución de continuidad del ventrículo izquierdo a nivel de la pared inferior. Derrame pleural bilateral, de mayor densidad en el hemitórax derecho, lo que indica un componente hemático. Cardiomegalia global severa, con dilatación importante de ambas aurículas, imagen compatible con trombo en la orejuela izquierda. Arteria pulmonar de calibre normal, permeable. Tubo traqueal bien posicionado, árbol traqueobronquial principal permeable. Extensa opacidad pulmonar parenquimatosa de relleno alveolar que compromete gran parte del campo pulmonar derecho, asociado a opacidades en vidrio esmerilado parcheadas en campo pulmonar izquierdo. Sondas enterales por esófago torácico con extremo distal dirigido al abdomen. Hay válvula protésica mitral y tricuspidea. Vía venosa central yugular interna derecha con extremo distal en vena cava superior. En la adquisición sin contraste llama la atención un aumento de la densidad del parénquima renal compatible con retención de medio de contraste yodado endovenoso.

IMPRESIÓN:
Perforación del ventrículo izquierdo con un voluminoso hematoma epicárdico y hemotórax derecho asociados. Extensa opacidad pulmonar, que predomina en el campo pulmonar derecho y más probablemente son de origen infeccioso. Trombo en la orejuela auricular izquierda. Signos de nefropatía, retención del medio de contraste.